Hallazgos: Examen técnicamente adecuado, con buena opacificación de la arteria pulmonar y sus ramas. No se observan defectos de llene en el árbol arterial pulmonar compatibles con trombos. Tronco de la arteria pulmonar de 27 mm de diámetro. Cámaras cardiacas de tamaño conservado, con relación VD/VI < 1. Grandes vasos mediastínicos de trayecto calibre habitual. Placas ateromatosas calcificadas en vasos supraaórticos y en aorta. Adenopatías paratraqueales superiores e inferiores derechas, paratraqueales inferiores izquierdas y subcarinal de hasta 17 mm. Superficies pleurales y pericardio sin alteraciones. Árbol traqueo-bronquial principal permeable. Trazas de enfisema centroacinar bilateral y enfisema paraseptal leve. Focos de condensación de distribución predominantemente periférica en el lóbulo medio, y los segmentos superiores, basales posteriores y mediales de ambos lóbulos inferiores, con mayor compromiso del lóbulo inferior izquierdo. Esqueleto torácico sin lesiones de aspecto agresivo. Secuela de fractura en el quinto arco costal izquierdo.
Impresión diagnóstica: Examen sin evidencias de tromboembolismo pulmonar. Neumonía multifocal, sin un patrón típico para COVID 19. Adenopatías mediastínicas. Enfisema pulmonar leve. Ateromatosis aórtica y de vasos supraaórticos. Fractura costal izquierda antigua.